Tomografía computada de tórax
Descripción de hallazgos: Examen técnicamente limitado por espiración y artefacto por movimiento. Tráquea y bronquios principales permeables. Ha progresado de engrosamiento nodular pleural de aspecto neoplásico descrito en tomografía previa, a modo de ejemplo el nódulo pleural del lóbulo superior derecho medía 9 x 10 mm y actualmente mide 36 x 30 mm, identifica una del aparición de nuevos nódulos, más evidentes en el lóbulo superior izquierdo. Moderado enfisema centrolobulillar, de predominio en lóbulos superiores. También se identifica engrosamiento septal liso, principalmente hacia el lóbulo superior derecho Derrame pleural bilateral, de leve cuantíaa derecha y severo a izquierda, donde determina atelectasia casi completa del lóbulo inferior. Se observa derrame pericárdico. Corazón de tamaño normal. Aorta elongada con calcificaciones parietales en el arco aórtico y placas hipodensas en troncos supraaórticos. Resto los ambas vasos mediastínicos de calibre normal. Adenopatías mediastínicas e hiliares pulmonares de hasta 14 mm. Esqueleto torácico sin lesiones destructivas ni infiltrativas evidentes. Leve dilatación del esófago torácico.
Impresión: Progresión del extenso compromiso neoplásico pleuropulmonar bilateral. Adenopatías mediastínicas. Enfisema pulmonar. Derrame pleural bilateral, severo a izquierda, donde determina atelectasia casi completa del lóbulo inferior ipsilateral. Ateromatosis aórtica y de troncos supraaórticos.